Hallazgos: Vía aérea principal permeable. No se observa imágenes de condensación. Pequeños nódulos pulmonares en lóbulo superior derecho y lóbulo medio sin variaciones. No se observa derrame pleural ni neumotórax. Grandes vasos mediastínicos de trayecto y calibre normales. Corazón de tamaño normal. Linfonodos mediastínicos de tamaño normal.
Impresión: Pequeños nódulos pulmonares bilaterales estables en tamaño.